TOMOGRAFÍA COMPUTADA DE TÓRAX
HALLAZGOS: Tráquea y bronquios permeables y de calibre normal. Leve condensación subpleural en segmentos posteriores de ambos lóbulos inferiores mayor a izquierda. Leve derrame pleural izquierdo. No se observan nódulos pulmonares. Grandes vasos de configuración. El tronco de la arteria pulmonar mide 22 mm. Corazón de tamaño normal. Leve derrame pericárdico. Linfonodos mediastínicos normales.
IMPRESIÓN DIAGNÓSTICA: Leve derrame pleural izquierdo. Leve condensación subpleural basal posterior bilateral mayor a izquierda.